Hallazgos: Árbol traqueo-bronquial principal permeable. Nódulo pulmonar calcificado en LSD, segmento apical de 2 mm, benigno (imagen 82). Superficies pleurales y pericardio sin alteraciones. Corazón de tamaño normal. Grandes vasos mediastínicos de trayecto y calibre normales. No se observa linfonodos mediastínicos aumentados de tamaño. Algunos linfonodos axilares izquierdos levemente aumentados de tamaño, inespecíficos. Esqueleto torácico sin lesiones traumáticas ni infiltrativas evidentes.
Impresión: Pequeñas adenopatías axilares izquierdas, inespecíficas. Resto del estudio sin hallazgos significativos.